Informe de TC de tórax
Hallazgos: Árbol traqueo-bronquial principal permeable. Pulmones adecuadamente insuflados, sin imágenes de condensación. Dos nódulos sólidos en el lóbulo superior derecho, uno de 4 mm ubicado en el segmento anterior (imagen 114) y otro subpleural de 2 mm en el segmento apical (imagen 78). Nódulo sólido de 5 mm en el segmento basal lateral del lóbulo inferior derecho (imagen 221). Opacidad en vidrio esmerilado de 5 mm ubicado en el segmento basal posterior del lóbulo inferior derecho (imagen 209). Superficies pleurales y pericardio sin alteraciones. Corazón de tamaño normal. Grandes vasos mediastínicos de trayecto y calibre normales. Algunos linfonodos paratraqueales inferiores de hasta 9 mm. No se observan lesiones óseas infiltrativas. Cambios degenerativos de la columna dorsal. Reservorio de quimioterapia en pared torácica anterior derecha, con extremo del catéter en vena cava superior.
Impresión diagnóstica: Pequeños nódulos sólidos y subsólidos derechos, de naturaleza indeterminada.